Hallazgos:
Tráquea y bronquios principales permeables. En el lóbulo superior derecho se observa un proceso cicatricial que compromete el segmento apical con leve retracción de estructuras broncovasculares y una lesión quística a este nivel que mide 1.1 cm. No se observan nódulos pulmonares ni focos de condensación o compromiso intersticial. En el mediastino los grandes vasos tienen configuración y calibre conservado. Corazón de tamaño normal. No se observan linfonodos aumentados de tamaño. Regiones retrocurales normales.

Impresión:
Examen sin evidencias de diseminación secundaria intratorácica.